DESCRIPCIÓN DE HALLAZGOS: Aorta torácica de calibre y trayecto conservados en todos sus segmentos. No se observa flap de disección, hematoma intramural ni cambios inflamatorios perivasculares. Válvula aórtica tricúspide, con adecuado grosor de sus velos. Las medidas de la raíz aórtica son: anillo 22 x 30 mm, porción sinusal 33 x 35 x 37 mm, unión sinotubular 32 x 30 mm, aorta ascendente proximal 32 x 32mm. El origen de las arterias coronarias impresiona normal. Arterias subclavias y vasos carotídeos de calibre normal. Arteria vertebral derecha hipoplásica, como variante anatómica. Orígenes de los troncos supraaórticos permeables y de calibre normal. No se observan colaterales sistémicas. Tronco de la arteria pulmonar de calibre normal, mide 28 mm de diámetro. Corazón de tamaño normal, con adecuado grosor de sus paredes. Linfonodos mediastínicos de tamaño normal. Tejido tímico en mediastino anterior. Superficies pleurales y pericardio sin alteraciones. Árbol traqueo-bronquial principal permeable. Pulmones adecuadamente insuflados, sin imágenes de condensación ni nódulos sospechosos. Esqueleto torácico sin lesiones.
IMPRESIÓN DIAGNÓSTICA: Examen sin hallazgos patológicos.